Informe de TC de tórax

Antecedentes clínicos:
Se cuenta con examen de Angiotac de tórax del 6 de septiembre de 2018.

Hallazgos:
Artefacto de movimiento que limita parcialmente examen. Tráquea y bronquios principales permeables. Respecto estudio previo se han agregado pequeños focos de condensación en segmento basal posterior del lóbulo inferior derecho y en el aspecto posterior del lóbulo superior izquierdo. También se han agregado algunos pequeños imágenes de relleno alveolar y opacidades nodulares de distribución peribroncovascular en el lóbulo inferior derecho, en segmento posterior del lóbulo superior derecho, lóbulo medio, língula y en el parénquima pulmonar visible en lóbulo inferior izquierdo. Corazón de tamaño normal. Calcificaciones en vasos coronarios. No se observa derrame pleural ni pericárdico. Grandes vasos mediastínicos de calibre conservado. Arco aórtico a derecha. Placas ateromatosas calcificadas en aorta y troncos supraaórticos. No se han agregado linfonodos mediastínicos aumentados de tamaño. Aumento del componente atelectásico del lóbulo inferior izquierdo. Persisten las atelectasias segmentarias y subsegmentarias del lóbulo inferior derecho y língula. Esqueleto torácico con lesiones líticas, sin cambios significativos. Catéter venoso izquierdo con extremo distal en vena cava superior. Nódulos suprarrenales izquierdo de 19 mm y derechos de 20 y 19 mm, de naturaleza indeterminada, sin cambios. Aumento de tamaño difuso de la glándula tiroides, con nódulos hipodensos de hasta 26 mm a izquierda.

Impresión diagnóstica:
Se han agregado pequeños focos de condensación y de relleno alveolar bilaterales, de aspecto infeccioso. Bocio multinodular. Resto del estudio sin cambios.